Informe de TC de tórax

Hallazgos:
Árbol traqueo-bronquial principal permeable. Leve dilatación bronquial cilíndrica en los lóbulos inferiores. Disminución significativa de volumen del lóbulo medio. Sin imágenes de condensación ni nódulos sospechosos. En el lóbulo inferior izquierdo se observan pequeños nódulos centrolobulillares y aumento atenuación en vidrio esmerilado peribronquial, que compromete los segmentos basal posterior y lateral. Superficies pleurales y pericardio sin alteraciones. Corazón de tamaño normal. En el mediastino anterior pre-vascular, se identifica una masa de 30 x 20 x 15 mm, con densidad de partes blandas, homogéneo y sin calcificaciones. Sus contornos se observan bien definidos y contacta en uno de sus márgenes con la pared anterior de la aorta ascendente. La lesión no sobrepasa los límites del pericardio. Grandes vasos mediastínicos de trayecto y calibre normales. Como variante anatómica, la arteria carótida común izquierda nace del tronco arterial braquio-cefálico derecho. Placas calcificadas en el arco aórtico. No se observa linfonodos mediastínicos aumentados de tamaño. Esqueleto torácico sin lesiones. Lesión quística de 24 mm en lóbulo tiroideo derecho.

Impresión:
Leve dilatación bronquial cilíndrica basal. Cambios inflamatorios peribronquiales y de la vía aérea distal en el lóbulo inferior izquierdo. Masa mediastínica que puede corresponder a un timoma. Hipoplasia del lóbulo medio.